HALLAZGOS:
Vía aérea principal permeable. Pequeño divertículo traqueal posterolateral derecho, no complicado. Secreciones escasas en la tráquea y bronquio fuente derecho. Estabilidad del compromiso pulmonar intersticial con elementos de fibrosis y sin panalización, caracterizado por vidrio esmerilado, reticulo bilateral peribroncovascular parchado y periférico, bronquiectasias y bronquiolectasias por tracción. Atenuación no homogénea del parénquima pulmonar con aspecto en mosaico, que sugiere atrapamiento aéreo. No aprecio nódulos sospechosos. Nódulos calcificados bibasales benignos. En particular no se han agregado opacidades pulmonares o cambios del intersticio sugerentes de edema pulmonar. No se aprecia derrame pleural. Cardiomegalia con crecimiento de cámaras derechas y de aurícula izquierda. Gruesas calcificaciones pericárdicas difusas, sin derrame. Calcificaciones en arterias coronarias, aorta y origen de los troncos supraaórticos. Adenopatías mediastínicas bilaterales e hiliares derechas sin cambios. El resto del estudio no muestra nuevos hallazgos.

IMPRESIÓN DIAGNÓSTICA:
Enfermedad pulmonar difusa fibrosante, con patrón inconsistente con UIP. Considerar neumonitis por hipersensibilidad crónica. No se han agregado nuevas opacidades pulmonares ni signos sugerentes de congestión pulmonar. La extensa calcificación pericárdica puede estar en contexto de una pericarditis constrictiva. Resto del estudio sin nuevos hallazgos.